Hallazgos:
Tráquea y bronquios principales permeables. Pulmones adecuadamente insuflados. No se observa imágenes de condensación ni nódulos pulmonares. Superficies pleurales lisas, sin derrame. Grandes vasos mediastínicos de trayecto y calibre conservado. Corazón de tamaño normal. Pericardio sin alteraciones. Linfonodos paratraqueales inferiores derechos de hasta 9 mm. Calcificaciones parietales en el arco de la aorta torácica. Hernia hiatal.

Impresión:
Sin evidencias de lesión neoplásica. Hernia hiatal.